Informe de TC de tórax
Hallazgos: Examen técnicamente adecuado, con buena opacificación de la arteria pulmonar y sus ramas. No se observan defectos de llene en el arterial pulmonar ni ramas principales compatibles con trombos. Tronco de la arteria pulmonar de 22 mm de diámetro. Cámaras cardiacas de tamaño conservado, con relación VD/VI < 1. Grandes vasos mediastínicos sin alteraciones. No se observan linfonodos mediastínicos aumentados de tamaño. Árbol traqueo-bronquial principal permeable. Dos nódulo de 3 mm. en segmento lateral del lóbulo medio. Banda atelectásica basal izquierda. Reservorio de quimioterapia en plano subcutáneo de hemitorax superior izquierdo.
Impresión: Examen sin evidencias de tromboembolismo pulmonar. Dos pequeños nódulos en lóbulo medio, de naturaleza indeterminada.